Hallazgos: Tráquea y bronquios principales permeables. Tubo traqueal a 44 mm de la carina. Aumento de volumen y densidad las partes blandas cervicales inferiores pretraqueales a nivel tiroideo, con presencia de escaso líquido y gas en relación trayecto de traqueostomía antiguo, que impresiona comunicar el lumen de la tráquea con la superficie cutánea, asociado a una pequeña colección líquida subcutánea de 20 mm. Atelectasia de los lóbulos inferiores hacia los segmentos posteriores, de similar cuantía que en examen previo. Tenue vidrio esmerilado perihiliar en los lóbulos superiores. No se observa nódulos pulmonares mayores de 4 mm. Derrame pleural leve bilateral, de similar cuantía que en examen previo. Corazón de tamaño normal. Superficie pericárdica sin alteraciones. Grandes vasos mediastínicos de calibre y trayecto conservados. No se observa colecciones mediastínicas. Catéter venoso central derecho con extremo distal en vena cava superior. No se observa linfonodos mediastínicos mayores de 10 mm de diámetro menor. Linfonodo hiliar derecho de 8 mm. Sonda enteral avanzada hasta el estómago. No se observa lesiones traumáticas ni destructivas evidentes.
Impresión: Signos de fístula traqueo-cutánea, según lo descrito. Atelectasias parciales de los lóbulos inferiores, de similar cuantía que en examen previo. Derrame pleural bilateral leve, sin cambios significativos. Tenue vidrio esmerilado en lóbulos superiores, inespecífico, pudiera ser inflamatorio o congestivo.